Informe de TC de tórax
Hallazgos: Tráquea y bronquios principales permeables. Traqueoceles en pared posterolateral derecha. No se observa focos de condensación. Finas atelectásias bibasales. Persiste nódulo pulmonar sólido de 7 mm de diámetro, que se ubica en el segmento anterior del lóbulo superior derecho, sin cambios significativos. Otra densidades nodulares bilaterales poco definidas, todas menores de 4 mm. Pequeña formación quística de 7 mm en el LII. Pleuras y pericardio normales. Corazón de tamaño normal. Aorta ascendente mide 43 mm de calibre. El resto de grandes vasos mediastínicos de calibre y trayecto conservado. Ateromatosis aorto coronaria y de ramas supra aórticas. Linfonodos mediastínicos e hiliares de tamaño normal. Esqueleto torácico sin lesiones infiltrativas ni traumáticas evidentes.
Impresión: Nódulos pulmonares bilaterales de naturaleza indeterminada, sin cambios significativos en relación a estudio tomográfico previo. Leve dilatación de la aorta ascendente. Ateromatosis aorto coronaria y de ramas supraaórticas.